Tomografía computada de tórax
Hallazgos: Artefacto en movimiento respiratorio que limita la evaluación. Árbol traqueobronquial principal permeable. Engrosamiento bronquial difuso y algunas imágenes de impactación mucosa de la vía aérea distal. Secreciones escasas en tráquea. Pequeñas opacidades nodulares centrolobulillares de distribución peribronquial, algunas de configuración tipo árbol en brote, algo mayores en número en el lóbulo superior derecho y hacía los segmentos basales de ambos lóbulos inferiores, donde asocian a mayor engrosamiento bronquial. No se identifican focos de condensación. Bandas parenquimatosas bibasales de aspecto atelectásico. No se identifican nódulos pulmonares de aspecto sospechoso. Pericardio fino, sin derrame. No se observa derrame pleural. Corazón de tamaño normal. Grandes vasos mediastínicos de calibre conservado. Finas placas calcificadas en arco aórtico. No se identifican linfonodos mediastínico mayores de 10 mm. Esqueleto torácico sin lesiones de aspecto agresivo.
Impresión: Engrosamiento bronquial ni opacidades nodulares centrolobulillares, sugerentes de bronquiolitis infecciosa bilateral. Ateromatosis aórtica.